Tomografía computada de tórax

Hallazgos:
El examen demuestra una masa espiculada en el segmento superior del lóbulo inferior derecho, la cual no contacta la pleura, se encuentra en íntima relación con el bronquio segmentario, y tiene un diámetro de 3.3 cm. Así mismo existen numerosas lesiones óseas de predominio lítico, las de mayor tamaño comprometiendo los segmentos posteriores de las costillas medias a derecha, con voluminoso componente de partes blandas, también hay varias lesiones que comprometen los cuerpos vertebrales dorsales, arcos costales derechos y el esternón. Adenopatía de centro hipodenso, con diámetro de 18 mm en el hilio pulmonar derecho, no observo adenopatías mediastínicas, axilares ni supraclaviculares. No hay derrame pleural ni pericárdico. No observo otras masas ni nódulos pulmonares.

Impresión:
Los hallazgos sugieren una neoplasia broncogénica primaria del lóbulo inferior derecho, con diseminación nodal al hilio ipsi lateral y múltiples implantes óseos.